Tomografía computada de tórax
Hallazgos: Tráquea ocupada parcialmente por material mucoso, así como del bronquio derecho. Pulmones poco insuflados, presentando moderado enfisema heterogéneo de predominio en lóbulos superiores con formación de bullas subpleurales. Consolidación sobre parénquima pulmonar enfisematoso en lóbulo medio y lóbulo inferior derecho, sin evidenciar cavitación. Pequeñas opacidades peribronquiales en el campo pulmonar izquierdo especialmente en su lóbulo superior. Atelectasia pasiva parcial de ambos lóbulos inferiores. Derrame pleural bilateral, con componente intracisural y zonas de organización a derecha. Corazón aumentado de tamaño, dilatación de aurícula izquierda. Moderada calcificación de la aorta y las coronarias. Adenopatía paratraqueal inferior derecha de 10 mm.
Impresión: Focos de condensación del lóbulo medio, lóbulo inferior derecho, pequeños focos peribronquiales en lóbulo superior izquierdo de aspecto inflamatorio - Infeccioso. Derrame pleural derecho, con signos de organización, moderado derrame pleural izquierdo. Parcial ocupación de la tráquea y bronquio derecho por material mucoso. Ateromatosis aortocoronaria, cardiomegalia , dilatación de aurícula izquierda.